Tomografía computada de tórax

Hallazgos:
Árbol traqueo-bronquial principal permeable. Tenues áreas de vidrio esmerilado de distribución subpleural en el segmento apical y anterior del lóbulo superior derecho y segmento anterior del lóbulo superior izquierdo. No se observan imágenes de condensación ni nódulos sospechosos. Tampoco hay imágenes sugerentes de laceración pulmonar. Bandas atelectásicas basales bilaterales, posiblemente determinadas por fenómenos hipoventilatorios. Superficies pleurales y pericardio sin alteraciones. Corazón de tamaño normal. Grandes vasos mediastínicos de trayecto y calibre normales. No se observan linfonodos mediastínicos aumentados de tamaño. Esqueleto torácico sin lesiones traumáticas ni infiltrativas evidentes.

Impresión:
Tenues áreas de vidrio esmerilado subpleural en el segmento anterior de ambos lóbulos superiores, inespecíficas, pueden corresponder a pequeños focos de contusión pulmonar.